TC de tórax
Hallazgos: Se logra adecuado contraste a nivel de arteria pulmonar y sus ramas segmentarias. No se identifican defectos de llene endoluminales compatibles con trombos. Arteria pulmonar de calibre normal, mide hasta 24 mm.. La relación ventrículo derecho - ventrículo izquierdo es menor a 1 y no se observa desviación del tabique interventricular hacia la izquierda. Grandes vasos mediastínicos de configuración habitual. Algunas placas de ateroma calcificado en el arco aórtico. Corazón de tamaño normal, sin derrame pericardico. Árbol tráqueo-bronquial principal de calibre normal y permeable. En el parénquima pulmonar no observan focos de condensación, derrame ni neumotórax. Se observan áreas de atenuación en mosaico y engrosamiento bronquial mas marcados en el lóbulo inferior izquierdo y superior derecho, asociado a áreas de enfisema centrolobulillar y paraseptal. Bandas atelectasicas bibasales. No se observa linfonodos mediastínicos mayores a 10 mm.
Impresión diagnóstica: Examen negativo para tromboembolismo pulmonar. Los hallazgos descritos a nivel del parénquima pulmonar son compatibles con bronquiolitis obliterativa. Ateromatosis cálcica aórtica.